Informe de TC de tórax
Hallazgos: Vía aérea principal permeable. No se observa focos de condensación. Pequeño nódulo pulmonar de 3 mm en el segmento apical de LSD (imagen 52). No se observa derrame pleural. Grandes vasos y mediastino permeables de calibre conservado. Corazón de tamaño normal. Linfonodos mediastínicos de tamaño normal. No se observa adenopatías axilares. Pequeña imagen nodular hipodensa en el LTI. Esqueleto sin lesiones destructivas.
Impresión: Pequeño nódulo pulmonar derecho de naturaleza indeterminada.